Hallazgos: Masa de 6 cm de diámetro en el eje mayor dependiente del aspecto posterior de la cúpula frénica izquierda. No se observa extensión infradiafragmática. Presenta pequeñas calcificaciones en su aspecto posterior. En examen previo se aprecia ausencia de realce con el medio de contraste. En cortes complementarios con RM se observa con contenido hiperintenso en secuencias T2 y discreta hiperintensidad en secuencias T1. En el lóbulo inferior izquierdo se identifica una estructura bronquial dilatada con su lumen parcialmente ocupado por secreciones, aparentemente no comunicada con el resto del árbol bronquial. Se observa rodeada por extensa zona de parénquima pulmonar de baja atenuación con algunas formaciones quísticas con contenido aéreo de paredes finas. Dilatación focal de estructuras bronquiales en el segmento superior del LII. Tráquea y bronquios principales permeables. Estructuras vasculares mediastínicas de trayecto y calibre normales. Pequeño nódulo tiroideo inferior izquierdo de 9 mm. No se observa linfonodos mediastínicos aumentados de tamaño. Corazón de tamaño normal. Pericardio fino.
Impresión diagnóstica: Masa pulmonar de aspecto quistico adyacente a la cúpula frénica izquierda ¿quiste broncogénico? Enfermedad de la vía aérea en LII, con imagen sugerente de broncocele. Bronquiectasias aisladas en el LID.